TC de tórax

Descripción de hallazgos:
Tubo traqueal bien posicionado. Tráquea y bronquios principales permeables. Ocupación por material mucoso del bronquio del lóbulo inferior derecho, parcial. Pulmones poco insuflados. Opacidades de relleno alveolar parcheado en ambos campos, predominando en la periferia del campo pulmonar derecho. Granuloma calcificado en el lóbulo inferior izquierdo. Neumotórax laminar bilateral. Derrame pleural laminar bilateral. Corazón aumentado de tamaño, imagen de prótesis mecánicas mitral y aórtica. En torno a la aorta ascendente se observa material con pequeñas burbujas de gas, probablemente de hemostasia. Drenajes mediastínicos y cavidad pleural derecha e izquierda in situ. Sonda por esófago torácico con extremo distal dirigido hacia abdomen. Catéter venoso derecho con extremo distal en vena cava superior, catéter de arteria pulmonar izquierdo con extremo distal en rama para el lóbulo inferior derecho. Pequeñas burbujas de gas en la región retro esternal, no observo colecciones. No se evidencia adenopatías. Imagen de abdomen superior muestra leve ascitis perihepática.

Impresión:
Opacidades parcheadas de relleno alveolar de predominio en campo pulmonar derecho, en el contexto clínico como primera posibilidad plantea neumonía multifocal. Cambios postquirúrgicos del mediastino según lo descrito. Mínimo hidroneumotórax bilateral, mínima ascitis.